Descripción de hallazgos:
Nódulo subpleural de 8 mm de diámetro en el lóbulo medio. El árbol traqueo bronquial principal se observa permeable. Las estructuras vasculares mediastínicas no presentan alteraciones. No observo linfonodos mediastínicos aumentados de tamaño. Cámaras cardíacas de tamaño normal. En ambas bases pulmonares se observa algunas áreas de atenuación en vidrio esmerilado, que tienden a desaparecer en decúbito prono por lo que

Impresión:
Fina banda atelectásica o cicatricial en el segmento lingular inferior. IR; Nódulo pulmonar de naturaleza indeterminada en el lobulo medio.